Informe de TC de tórax

Hallazgos:
Examen técnicamente adecuado, con buena opacificación de la arteria pulmonar y sus ramas. Defectos de llene en algunas ramas subsegmentarias de la arteria pulmonar para los segmentos apical y anterior del LSD, basal posterior de ambos LLII y apicoposterior del LSI, sugerentes de trombos. Tronco de la arteria pulmonar de 32 mm de diámetro. Leve dilatación del ventrículo derecho, en eje axial estricto mide 55mm de diámetro, con relación VD/VI > 1. Aorta torácica de calibre normal. Linfonodos subcarinales de 12 mm. El resto de los linfonodos mediastínicos de tamaño normal. Superficies pleurales y pericardio sin alteraciones. No se observa derrame pleural. Árbol traqueo-bronquial principal permeable. Tubo traqueal a 43mm de la carina, bien posicionado. Extenso vidrio esmerilado que compromete casi en su totalidad todos los lóbulos pulmonares, con respecto de algunas áreas apicales y en regiones anteriores. Focos de condensación de predominio periférico en segmentos anteriores de los lóbulos superiores y segmento medial del lóbulo medio. Numerosos nódulos peribroncovasculares de predominio en lóbulos superiores y segmentos superiores de ambos lóbulos inferiores. Esqueleto torácico sin lesiones traumáticas. Espondilosis dorsal. Catéter venoso central yugular derecho con extremo distal en la vena cava superior.

Impresión:
Tromboembolismo pulmonar de ramas subsegmentarias bilaterales de aspecto reciente, con algunos signos que sugieren sobrecarga ventricular derecha. Extenso compromiso por vidrio esmerilado bilateral y algunos focos de condensación periféricos, acordes con antecedentes neumonía por agente conocido (Covid 19). Nódulos pulmonares peribronquiales de predominio en regiones superiores de aspecto infamatorio infeccioso. Si bien pudieran estar en contexto de presentación atípica para infección por germen conocido, considerar la posibilidad de sobreinfección agregada.